TC DE TÓRAX
DESCRIPCIÓN DE HALLAZGOS: Árbol traqueo bronquial principal permeable. Parénquima pulmonar sin imágenes de condensación ni nódulos. No se observa linfonodos mediastínicos aumentados de tamaño. Corazón de tamaño normal. pericardio sin alteraciones. Grandes vasos mediastínicos son de trayecto y calibre normales. No se observa derrame pleural. Esqueleto torácico sin evidencias de lesión ósea destructiva.
IMPRESIÓN: Examen sin evidencias de diseminación torácica de primario conocido.